Descripción de hallazgos: Válvula aórtica tricúspide, con severa calcificación de sus de sus velos y movilidad limitada. El índice de calcio valvular aórtico es de 3016.7 UA. Presenta doble jet eyectivo acentuado y además un jet de regurgitación al menos moderado. La aorta presenta placas calcificadas en el cayado y porción descendente. Pequeña placa calcificada en aorta ascendente. Las medidas de la raíz aórtica son: Anillo: 25 x 17 mm. Área valvular 3,94 mm². Perímetro del anillo: 7.7 cm. Porción sinusal: 33 x 33 x 36 mm. Altura del anillo a la coronaria izquierda es de 9.9 mm y a la coronaria derecha 8.7 mm. Unión sinotubular: 25 mm. Aorta ascendente proximal: 36,4mm Aorta ascendente distal: 37,8 mm. Ángulos de proyección: LAO 6°, caudal 5°. Vasos supraaórticos: De calibre conservado, pequeñas placas cálcicas en tronco braquiocefálico derecho y origen de carótida común izquierda. Aorta abdominal: Presenta un calibre mínimo de 14 mm, inmediatamente proximal a la bifurcación en vasos ilíacos. Moderada cantidad de placas calcificadas parietales. Troncos viscerales muestran calcificaciones en el origen de tronco celíaco y arteria mesentérica superior. Accesos vasculares: En el eje ilio femoral derecho el diámetro mínimo es de 7 mm a nivel de la femoral común. Calcificación parietal leve a nivel ilíaco y en femoral común. Moderada tortuosidad en segmento ilíaco. El diámetro mínimo en el eje ilio femoral izquierdo es de 7, 5 mm en segmento femoral común. Calcificación parietal leve a nivel femoral e ilíaco. Leve tortuosidad en el segmento ilíaco. Otros hallazgos: Aumento de grosor de las paredes del VI, la pared septal mide 11 mm y la pared lateral 11 mm. La arteria pulmonar es de calibre normal, mide 27 mm. No se observa derrame pericárdico. Parénquima pulmonar visible sin alteraciones significativas. Hígado de forma, tamaño y densidad conservados, con una imagen hipodensa de aspecto quístico de 3 mm del segmento lateral. Leve adelgazamiento del parénquima renal izquierdo. Quistes parapiélicos renales bilaterales. Flebolitos pelvianos. Sutura entero-colónica en flanco derecho. Divertículos en colon sin signos de complicación. Marcado aumento de la densidad de la raíz del mesenterio, con lesión nodular sólida de 17 mm y algunos linfonodos menores de 10 mm. No se observa líquido libre peritoneal. Secuelas de fracturas costales anteriores derechas.
Impresión: Ateromatosis aortocoronaria y de vasos supraaórticos. Accesos vasculares iliofemorales de amplitud suficiente en este estudio no contrastado. Hipertrofia ventricular izquierda. Signos de paniculitis mesentérica, con nódulo sólido en la raíz del mesenterio, de naturaleza indeterminada. Divertículos de colon sin signos de complicación.